TC de tórax

Descripción de hallazgos:
Se compara con tomografía previa del 19.01.2009 Ell compromiso en ambas bases pulmonares, caracterizado por distorsión del parénquima, reticulo intralobulillar, bronquiectasias y bronquiolectasias no presenta variaciones. Discreto aumento de las opacidades perifericas en el segmento anterior del lóbulo superior derecho, con aparición de algunas bronquiolectasias por tracción en esa zona, lo que indica desarrollo de fibrosis. Persiste también la dilatación del esófago toráxico, con nivel hidroaéreo en su interior . En el mediastino los grandes vasos son de trayecto habitual, existiendo moderada dilatación del tronco de la arteria pulmonar, que alcanza 33 mm . Linfonodos mediastínicos discretamente aumentados de tamaño, sin cambios. No observo derrame pleural.

Impresión:
Control de enfermedad pulmonar difusa secundaria a esclerodermia, en general estable, salvo un discreto desarrollo de fibrosis cortical en el segmento anterior del lobulo superior derecho. Probable hipertensión pulmonar.